DESCRIPCIÓN DE HALLAZGOS:
Árbol tráqueo-bronquial principal permeable. Grandes vasos mediastínicos de trayecto y calibre normal. Pulmones bien insuflados, sin sombras de condensación. Pequeño nódulo de 2mm en el segmento apical del lobulo superior derecho, de menor tamaño respecto a examen previo. Banda atelectásica subsegmentaria basal derecha. No se observa derrame pleural. No se observa linfonodos mediastínicos aumentados de tamaño. Corazón de tamaño normal. Estructura ósea sin alteraciones.

IMPRESIÓN:
Nódulo pulmonar de aspecto indeterminado (de menor tamaño en relacion a examen previo). Banda atelectasica subsegmentaria basal derecha.